Hallazgos:
Se obtuvo adecuada representación del tronco de la arteria pulmonar y sus ramas. La relación entre ventrículo derecho e izquierdo es menor a 1. El tronco de la arteria pulmonar mide 32 mm de diámetro. No se observa defectos de llenado en ramas arteriales pulmonares en forma bilateral. Bandas atelectásicas en lóbulo inferior derecho asociadas a pequeño foco de condensación adyacente. No se identifica derrame pleural. Derrame pericárdico laminar. Calcificación del anillo valvular mitral. Múltiples calcificaciones en arco aórtico, aorta descendente y arterias coronarias. Tiroides aumentada de tamaño con múltiples nódulos hipodensos, uno de los cuales se proyecta a cavidad torácica.

Impresión:
Examen negativo para tromboembolismo pulmonar. Discreta dilatación del tronco de la arteria pulmonar. Derrame pericárdico laminar. Estenosis mitral. Ateromatosis cálcica aorto-coronaria. Bocio multinodular.